Hallazgos: Árbol tráqueo bronquial principal permeable. Pequeña opacidad asociada a la cisura mayor del pulmón derecho. No observo signos de condensación ni nódulos. Pequeño engrosamiento nodular pleural superior derecho, inespecíficos. Pericardio sin alteraciones. Corazón de tamaño normal. Grandes vasos mediastínicos de trayecto y calibre normal. No se observan linfonodos mediastínicos aumentados de tamaño. Linfonodos hiliares prominentes, especialmente a derecha. No se observan lesiones óseas traumáticas ni destructivas. Nódulo suprarrenal izquierdo de 20 mm con densidad de hasta 46 UH con uso de contraste.
Impresión: Linfonodos hiliares levemente aumentados de tamaño, inespecíficos. Nódulo suprarrenal izquierdo.